Informe de TC de tórax

Antecedentes clínicos:
Neoplasia oculta. Síndrome de secreción inadecuada de a derecha.

Hallazgos:
Tráquea y bronquios permeables. Leve engrosamiento de paredes bronquiales. Atelectasia completa del lóbulo medio sin factor obstructivo o una lesión nodular asociada. No se observan focos de condensación o nódulos sospechosos. Superficies pleurales normales. Aorta torácica y arteria pulmonar de calibre conservado. Placas de ateroma la pared aórtica y arterias coronarias. Corazón aumentado a expensas de la aurícula izquierda. Calcificación y esclerosis en la válvula mitral. Linfonodos mediastínicos e hiliares de tamaño normal. Estructura ósea sin lesiones destructivas o infiltrativas.

Impresión diagnóstica:
Examen sin hallazgos sugerentes de una enfermedad neoplásica en el tórax. Atelectasia del lóbulo medio. Valvulopatía mitral. Dilatación de la aurícula izquierda. Aterosclerosis aórtica y coronaria.